TC de tórax

Hallazgos:
Árbol traqueo-bronquial principal permeable. Pulmones sin imágenes de condensación, nódulo de 4 mm en el lóbulo medio de menor densidad, impresiona corresponder a una impactación mucosa, sin cambios con respecto a estudio anterior (imagen 162), no han aparecido nuevos nódulos mayores de 5mm. Superficies pleurales y pericardio sin alteraciones. Corazón de tamaño normal. Grandes vasos mediastínicos de trayecto y calibre normales. No se observa linfonodos mediastínicos mayores de 10 mm. Leve signos de espondilosis dorsal, resto del esqueleto torácico sin lesiones infiltrativas.

Impresión:
Sin signos de diseminación secundaria.